Hallazgos:
Árbol traqueo-bronquial principal permeable. Pulmones adecuadamente insuflados, sin imágenes de condensación ni nódulos sospechosos. Cambios de aspecto fibrocicatriciales biapicales, sin cambios. Superficies pleurales y pericardio sin alteraciones. Corazón de tamaño normal. Grandes vasos mediastínicos de trayecto y calibre normales. No se observan linfonodos mediastínicos aumentados de tamaño. Nódulo hipodenso tiroideo izquierdo de aproximadamente 15 mm. , no identificado en estudio previo (que corresponde a tomografía sin contraste). Esqueleto torácico sin lesiones traumáticas ni infiltrativas evidentes. Pectus excavatum.

Impresión:
Examen sin evidencia de diseminación torácica. Nódulo tiroideo izquierdo, a caracterizar dirigidamente con ultrasonido.